Hallazgos:
Tráquea y bronquios de calibre normal, permeables. Divertículo traqueal. Engrosamiento intersticial reticular periférico de predominio en ambas bases pulmonares asociado a áreas de vidrio esmerilado, con leve respeto subpleural, con algunas bronquiolectasias por tracción, estable respecto de estudios previos. No se observa panal. No se han agregado áreas de condensación. Nódulos y opacidades nodulares en el pulmón derecho, estables en tamaño. No han aparecido otros nódulos. Quistes pulmonares de hasta 36 mm en lóbulo inferior izquierdo, sin cambios. No hay evidencia derrame pleural. Corazón aumentado tamaño. Calcificación del anillo valvular mitral y en arterias coronarias. Arteria pulmonar de calibre normal. Aorta calibre normal, con placas de ateroma calcificadas en las paredes. No se han agregado adenopatías en mediastino. Adenopatías axilares izquierdas de hasta 15 mm, estables. Hernia del hiato por deslizamiento. No se han agregado lesiones óseas destructivas. Calcificación puntiforme mamaria derecha. Quistes corticales renales simples.

Impresión:
Enfermedad intersticial pulmonar difusa con algunos elementos de fibrosis, con patrón sugerente de NSIP. Nódulos pulmonares derechos, estables. Cardiomegalia. Ateromatosis coronaria. Adenopatías axilares izquierdas, inespecíficas y sin cambios.